TC de tórax
Descripción de hallazgos: Aorta elongada. Discreta dilatación de la aorta ascendente. Calcificaciones en el plano valvular aórtico. Abundantes placas calcificadas en la pared aórtica y arterias coronarias. No se observa imagen de disección o hematoma intramural. Imagen quística paraesofágica izquierda a la altura de la pared posterior de la aurícula izquierda, de aproximadamente 6,6 cm. de longitud y 4,3 cm. de diámetro. El árbol traqueo bronquial principal se observa permeable. No se observa linfonodos mediastínicos aumentados de tamaño. Cámaras cardíacas aumentadas de tamaño. Calcificaciones en el anillo de la válvula mitral.
Impresión: Ateromatosis cálcica aórtica y coronaria. Formación quística paraesofágica izquierda. Examen negativo para síndrome aórtico agudo.